Informe de TC de tórax

Hallazgos:
Vía aérea principal permeable. Cambios postquirúrgicos en el pulmón derecho. No se observa focos de condensación ni nódulos pulmonares de carácter sospechoso. Líquido pleural laminar derecho residual. Grandes vasos mediastínicos permeables y de calibre normal. Corazón de tamaño conservado. No se observa derrame pericárdico. No se observa adenopatías. Esqueleto torácico sin lesiones destructivas. Secuelas de fractura del sexto arco costal posterior derecho.

Impresión:
Sin evidencias de diseminación secundaria. Cambios quirúrgicos pulmonares derechos.